TOMOGRAFÍA COMPUTADA DE TÓRAX
HALLAZGOS: Árbol traqueo-bronquial principal permeable. Pulmones adecuadamente insuflados, sin imágenes de condensación, tampoco se observan nódulos mayores a 6 mm. Nódulo de 2 mm en el segmento superior del lóbulo inferior izquierdo. No se observa derrame pleural ni pericárdico. Corazón de tamaño normal. Grandes vasos mediastínicos de trayecto y calibre normales. Tenue ateromatosis aórtica. Arco de la vena ácigos y vena ácigos dilatados. No se observan linfonodos mediastínicos aumentados de tamaño. Sutura mediastínica anterior. Alambres de esternotomía continuos. Esqueleto torácico sin lesiones.
IMPRESIÓN: Nódulo pulmonar izquierdo, inespecífico. Dilatación de la vena ácigos.